TC de tórax
Hallazgos: Árbol traqueo bronquial principal permeable, con signos de lobectomía superior derecha y lobectomía parcial de lóbulo medio. No se observa focos de condensación. Incontables nódulos sólidos y masas dispersas en ambos campos pulmonares, de mayor tamaño y cuantía que en examen previo. Algunos nódulos se han cavitado. En el segmento basal medial del lóbulo inferior izquierdo, contactando la superficie mediastínica, se observa una masa de 78 x 65 mm, de mayor tamaño que en estudio previo. Bandas atelectásicas en el segmento medial del lóbulo medio, segmento lingular, y ambos segmentos basales posteriores. Engrosamiento irregular pleural izquierdo, asociado a leve derrame. No se observa neumotórax ni derrame pericárdico. Corazón de tamaño normal. Grandes vasos mediastínicos de trayecto y calibre conservados. No se observa linfonodos mediastínicos mayores de 10 mm. Esqueleto torácico sin lesiones traumáticas ni infiltrativas evidentes. Catéter de quimioterapia con reservorio en la región supraclavicular izquierda, con extremo distal proyectado en tronco braquiocefálico izquierdo. Hiperplasia tímica.
Impresión: Aumento de tamaño de nódulos y masas pulmonares bilaterales compatibles con implantes secundarios. Leve derrame pleural izquierdo. Hiperplasia tímica.